INFORME DE TC DE TÓRAX

HALLAZGOS:
Árbol traqueobronquial permeable. En el segmento basal posterior del lóbulo inferior derecho se aprecia un nódulo sólido de 9 mm. No se observan áreas de condensación. Corazón de tamaño normal. Grandes vasos mediastínicos de trayecto y calibre normales. No se observan linfonodos mediastínicos aumentados de tamaño. Superficies pleurales y pericárdicas de aspecto conservado. Esqueleto torácico sin alteraciones. Hernia diafragmática posterior izquierda con contenido adiposo.

IMPRESIÓN:
Nódulo en lóbulo inferior derecho de naturaleza indeterminada.